TC de tórax
Descripción de hallazgos: Vía aérea principal permeable. Traqueostomía bien posicionada. Secreciones y medio de contraste en el lumen de la tráquea proximal a la traqueostomía. Persiste sin cambios de cuantía el moderado a extenso derrame pleural derecho y leve a izquierda, con densidad de agua, sin signos de loculación. No se observa neumotórax. Atelectasia completa del lóbulo inferior izquierdo y de gran parte del lóbulo inferior derecho. Grandes vasos mediastínicos permeables y de calibre conservado. Corazón de tamaño normal. Leve derrame pericárdico. Calcifiaciones en arterias coronarias. Pequeña adenopatía paracardíaca derecha de 9 mm, sin cambios. Dos sondas enterales avanzadas a abdomen. Catéter yugular izquierdo con extremo distal insinuado en vena cava superior. Catéter epicutáneo izquierdo con extremo distal en vena cava superior. No se observa lesiones óseas traumáticas o destructivas.
Impresión diagnóstica: Derrame pleural derecho moderado a extenso y leve a izquierda, sin cambios. Atelectasia de los lóbulos inferiores. Ateromatosis coronaria.